Tomografía computada de tórax

Descripción de hallazgos:
Examen técnicamente adecuado, con buena opacificación de la arteria pulmonar y sus ramas. No se observan defectos de llene en el árbol arterial pulmonar compatibles con trombos. Tronco de la arteria pulmonar de 33 mm de diámetro, medía 31 mm en tomografía del 13/11/15. Ventrículo derecho dilatado, con una relación VD/VI > 1. Grandes vasos mediastínicos sin alteraciones. No se observan linfonodos mediastínicos aumentados de tamaño. Superficies pleurales y pericardio sin alteraciones. Árbol traqueo-bronquial principal permeable. Pulmones disminuidos de volumen, con alteración difusa de la arquitectura caracterizada por panalización cortical, de predominio basal, escasas opacidades reticulares y bronquiectasias por tracción, las que impresionan haber aumentado respecto de tomografía del 13/11/15. Esqueleto sin lesiones óseas destructivas evidentes.

Impresión:
Examen sin evidencias de tromboembolismo pulmonar. Enfermedad pulmonar difusa fibrosa, la cual muestra progresión respecto de tomografía del 13/11/15. Dilatación del ventrículo derecho y del tronco de la arteria pulmonar, hallazgos que pueden estar en contexto de hipertensión pulmonar.